Hallazgos:
Se obtuvo regular representación con medio de contraste del tronco de la arteria pulmonar y sus ramas. Se observan defectos de llenado con características de trombos en tronco anterior y sus ramas, de la arteria para el lóbulo medio y en arteria para el lóbulo inferior derecho y sus ramas. Se observan defectos de llenado también en ramas pulmonares izquierdas, aunque son menos evidentes La relación ventrículo derecho-izquierdo es menor a uno. El calibre de la arteria pulmonar principal es normal, midiendo 24 mm. Corazón de tamaño normal. No se observa derrame pericárdico. Aorta de calibre normal con algunas placas de ateroma calcificadas, al igual que en arterias coronarias. El calibre de las arterias bronquiales es limítrofe. No se observa linfonodos mediastínicos mayores a 10 mm de diámetro. No se observa focos de condensación en el parénquima pulmonar.

Impresión:
Tromboembolismo pulmonar, sin signos de sobrecarga ventricular derecha.